Descripción de hallazgos: Adecuada opacificación de la arteria pulmonar y sus ramas. No se observan defectos de llene en el árbol arterial pulmonar compatibles con trombos. Tronco de la arteria pulmonar mide 26 mm. Cámaras cardiacas de tamaño conservado, con relación VD/VI menor a 1. Grandes vasos mediastínicos de calibre y trayecto conservados. No se observa linfonodos mediastínicos aumentados de tamaño. Superficie pleural y pericardio sin alteraciones. Árbol traqueo bronquial principal permeable. Escasas atelectasias subsegmentarias bibasales, dadas por hipoinsuflación y pequeño quiste de 6 mm en el segmento lateral del LM. No se observan imágenes de condensación ni nódulos. Tenue enfisema centro lobulillar en lóbulos superiores. Esqueleto torácico sin lesiones destructivas. Masa hipodensa del espesor del músculo pectoral menor derecho, de contenido adiposo, bien delimitada, con realce periférico similar al músculo, y pequeñas trabeculaciones lineales hiperdensas en su interior y un borde circunferencial de densidad similar al músculo, de 32 x 35 mm.
Impresión diagnóstica: Examen negativo para tromboembolismo pulmonar. Masa hipodensa del pectoral menor, de estirpe lipomatosa, se sugiere complementar estudio con resonancia magnética.